INFORME DE TC DE TÓRAX

HALLAZGOS:
Traquea de calibre conservado, permeable. Atelectasia cicatricial completa y bronquiectasias en el LSD Bronquiectasias cilíndricas y arrosariadas en lóbulo medio, lóbulo superior izquierdo y segmentos basales superiores de ambos lóbulos inferiores. Nódulos de aspecto sólido en el lóbulo medio, que mide 6 mm. No se observa imágenes de condensación. Enfisema paraseptal y centrolobulillar de escasa cuantía, de predominio en lóbulos superiores. Opacidades en bandas en lóbulo superior izquierdo y bibasales, de aspecto cicatricial. Engrosamiento pleural y discreto derrame derecho. Aumento de calibre de la arteria pulmonar principal, mide 32 mm. Placas de ateroma calcificadas en arco aórtico y arterias coronarias. Corazón de tamaño conservado. Pericardio sin alteraciones. Linfonodos paratraqueales superiores e inferiores, para aorticos y subcarinales, algunos de ellos calcificados. Hernia hiatal por deslizamiento, con ascenso de fondo y cuerpo gástrico.

IMPRESIÓN:
Bronquiectasias en lóbulo medio, lóbulo superior izquierdo y segmentos basales superiores de ambos lóbulos inferiores. Atelectasia cicatricial del lóbulo superior derecho. Aumento de calibre de la arteria pulmonar. Nódulo pulmonar derecho de naturaleza indeterminada. Gran hernia hiatal.